INFORME DE TC DE TÓRAX
HALLAZGOS: Vía aérea principal permeable. Ascenso del hemidiafragma derecho, con atelectasia parcial de los lóbulos medio e inferior derecho. No se observa focos de condensación ni nódulos pulmonares mayores de 4 mm. Imágenes aisladas de enfisema centrolobulillar. No se observa derrame pleural. Persisten los signos de trombosis crónica yugular bilateral, subclavia y braquiocefálica izquierdas, con endoprótesis trombosada en vena braquiocefálica izquierda. Circulación colateral venosa toracoabdominal. Restantes vasos del mediastino permeables y de calibre conservado. Corazón de tamaño normal, sin derrame pericárdico. No se observa adenopatías mediastínicas. Esqueleto sin lesiones infiltrativas.
IMPRESIÓN: Sin evidencia de diseminación secundaria y sin cambios significativos.